Informe de TC de tórax
Hallazgos: Extenso derrame pleural a derecha con colapso global del lóbulo inferior derecho y parcial del lóbulo medio y superior. No se observan masas pleurales. Pulmón izquierdo sin alteraciones, salvo algunas densidades reticulares periféricas en el segmento lingular inferior, inespecifícas. No observo nódulos ni masas pulmonares. El árbol tráqueo bronquial principal se observa permeable. Cámaras cardíacas de tamaño normal. Estructuras vasculares mediastínicas sin alteraciones salvo algunas placas calcificadas en las paredes aórticas. No observo linfonodos mediastínicos aumentados de tamaño. Signos de daño hepático crónico. Abundante circulación colateral portosistémica. Esplenomegalia. Ascitis.